Tomografía computada de tórax
Descripción de hallazgos: Vía aérea principal permeable. Ascenso del hemidiafragma derecho, secundario a gran masa del lóbulo hepático derecho. No se observa imágenes de condensación. Densidades lineales parenquimatosas en el vértice del pulmón derecho, de aspecto residual. Se observan al menos 9 nódulos pulmonares bilaterales de hasta 4 mm. Atelectasias subsegmentarias del lóbulo inferior izquierdo. No se observa derrame pleural ni neumotórax. Grandes vasos mediastínicos permeables. Disminución de calibre de la vena cava inferior a nivel de su desembocadura en la aurícula derecha y área heterogénea intraluminal con aspecto de una invasión tumoral. Leve aumento de calibre del cayado de la vena ácigos. Tronco de la arteria pulmonar de calibre normal. Placas ateromatosas calcificadas parietales en la aorta. Corazón de tamaño normal. Adenopatía paracardíaca de 19 mm y adenopatías en la cadena mamaria derecha de hasta 10 mm. Nódulos hipodensos tiroideos bilaterales de hasta 10 mm.
Impresión diagnóstica: Nódulos pulmonares bilaterales de naturaleza indeterminada. Disminución de calibre de vena cava inferior secundario a compresión extrínseca e invasión. Adenopatías paracardíaca y en la cadena mamaria derecha. Nódulos tiroideos bilaterales.